Tomografía computada de tórax
Hallazgos: Árbol traqueo-bronquial principal permeable. Secreciones en porción proximal y media de la tráquea. No se observan focos de condensación. Atelectasia discoidea basal lateral derecha. Atelectasias subsegmentarias en lóbulo medio e inferior izquierdo. No se observa nódulos pulmonares mayores de 4 mm, Tenues cambios fibróticos pulmonares paramediastínicos superiores, sin cambios. Superficies pleurales y pericardio sin alteraciones. Corazón de tamaño normal. Grandes vasos mediastínicos de trayecto y calibre normales. No se observa linfonodos mediastínicos aumentados de tamaño. Esqueleto torácico sin lesiones traumáticas ni infiltrativas evidentes. Reservorio subcutáneo pectoral derecho con catéter con extremo distal en vena cava superior.
Impresión: Examen sin evidencias de diseminación secundaria.